Tomografía computada de tórax

Hallazgos:
Al igual que en el estudio previo hay un compromiso pulmonar difuso, caracterizado por opacidad en vidrio esmerilado, algunos septos engrosados, sin destrucción ni alteración de la arquitectura pulmonar. Se asocia a una opacidad nodular con broncograma aéreo de 1 cm en el segmento lingular inferior. Tanto el compromiso difuso como la imagen nodular descrita no presentan variaciones al comparar con estudio previo. En mediastino no se observa adenopatías. La aorta presenta moderada ateromatosis parietal, la arteria pulmonar de calibre normal. Corazón de tamaño normal. No hay derrame pleural ni pericárdico. No observo lesiones óseas.

Impresión:
Compromiso pulmonar difuso y opacidad nodular lingular, estables respecto a control previo.